TC de tórax

Hallazgos:
Árbol tráqueo-bronquial principal permeable. Grandes vasos mediastínicos de trayecto y calibre normal. Aorta con calcificaciones parietales Pulmones hipoinsuflados, sin sombras de condensación. Se observa patrón reticular bilateral de predominio periférico y basal, asociado a panal de abejas y bronquiolectasias por tracción. Dos nódulos calcificados de 3mm y 2mm de diámetro en el segmento superior del lóbulo inferior derecho. Nódulo calcificado de 2mm de diámetro en el segmento medial del lóbulo medio. Nódulo calcificado de 3mm de diámetro en el segmento anteromedial basal del lóbulo inferior izquierdo. Nódulo de 2mm de diámetro en el segmento apical del lóbulo superior derecho. Enfisema paraseptal en ambos lóbulos superiores. No se observa derrame pleural. Linfonodos medistinicos aumentados de tamaño. Corazón de tamaño normal. Calcificaciones coronarias. Estructura ósea sin alteraciones.

Impresión diagnóstica:
Enfermedad pulmonar difusa con patrón de neumonia intersticial usual. Nódulos calcificados en segmento descritos de aspecto benigno Nódulo de 2mm de diámetro en segmento apical del lóbulo superior derecho de naturaleza indeterminada. Ateromatosis cálcica aórtica y coronaria.